Informe de TC de tórax

Descripción de hallazgos:
Árbol tráqueo-bronquial principal permeable, con disminución del calibre traqueal, secundario al aumento del tamaño de la glándula tiroides, que desplaza los vasos supraaórticos, ya descrito. Persiste engrosamiento bronquial del lóbulo inferior izquierdo. Han disminuido significativamente los focos de condensación en língula y lóbulo inferior izquierdo, persistiendo vidrio esmerilado. Ha aparecido atelectasia de los segmentos basales del lóbulo inferior derecho y persiste el vidrio esmerilado en el segmento lateral basal. Ha aumentado el derrame pleural de forma bilateral, mayor a derecha, sin signos de complicación. Corazón difusamente aumentado de tamaño. Leve derrame pericárdico, sin cambios. Aumento calibre del tronco de la arteria pulmonar, mide 35 mm, sin cambios. Aorta de trayecto y calibre normal. En particular, no se observa trombosis ni compresión de la vena cava superior. No se observa linfonodos mediastínicos aumentados de tamaño. Leve cantidad de líquido libre periesplénico y perihepático, sin cambios. Esqueleto óseo sin lesiones traumáticas ni destructivas

Impresión diagnóstica:
Disminución del los focos de condensación en língula y LII. Atelectasia del LID. Derrame pleural bilateral de mayor cuantía, mayor a derecha. Resto sin cambios.